TOMOGRAFÍA COMPUTADA DE TÓRAX
HALLAZGOS: Árbol traqueo bronquial principal permeable. En el parénquima pulmonar la opacidad descrita en radiografía previa corresponde a una atelectasia subsegmentaria del segmento medial del lóbulo medio asociada a la imagen del paquete adiposo epipericárdico derecho. Atelectasia discoidea del segmento basal posterior del lóbulo inferior derecho. Nódulo no calcificado de 4 mm en el plano cisural derecho adyacente al segmento basal anterior y un nódulo de unos 2 mm en el segmento posterior del lóbulo superior derecho, también se observa un nódulo calcificado subpleural de 3 mm en el segmento basal anterior derecho. No hay derrame pleural. No se observa adenopatías mediastínicas. El corazón es de tamaño normal. Aorta y arteria pulmonar de calibre normal, finas placas ateromatosas calcificadas en el arco aórtico.
IMPRESIÓN: Finas atelectasias subsegmentarias a derecha. Pequeños nódulos pulmonares de naturaleza más probablemente benigna, dado su pequeño tamaño.